TC DE TÓRAX
HALLAZGOS: Vía aérea principal permeable. Persisten los pequeños focos de condensación periféricos y el engrosamiento y retracción pleuroparequimatosa en el aspecto posterolateral de los lóbulos superiores y del segmento superior de los lóbulos inferiores, sin variaciones significativas. No se observa foco de condensación ni nódulos sospechosos. No se identifica derrame pleural ni pericárdico. No se identifica adenopatías hiliares ni mediastínicas. Grandes vasos mediastínicos de trayecto y calibre normal. Dilatación de arterias bronquiales superiores hasta 2,5 mm y de la arteria frénica derecha. Corazón de tamaño normal. Lesión esclerótica del cuerpo vertebral de T2, sin cambios. Reservorio de quimioterapia en región pectoral derecho con catéter que tiene su extremo distal en vena cava superior.
IMPRESIÓN: Examen sin signos de diseminación secundaria torácica. Compromiso pleuroparenquimatoso de lóbulos superiores, sugerente de fibroelastosis pleuropulmonar, estable. Dilatación de arterias bronquiales.